Tomografía computada de tórax

Descripción de hallazgos:
Vía aérea central permeable. Leve dilatación bronquial en el lóbulo medio. No se observa focos de condensación ni nódulos pulmonares de carácter sospechoso. Superficies pleurales sin alteraciones. Corazón de tamaño normal. No se observa derrame pericárdico. Grandes vasos mediastínicos de trayecto y calibre habituales. Ateromatosis cálcica del arco aórtico, aorta descendente y troncos supraaórticos. Dilatación de arterias bronquiales desde aorta descendente proximal, alcanzan hasta 3,5 mm. No se observa adenopatías mediastínicas, hiliares ni axilares. Pequeña hernia hiatal por deslizamiento. No se observa lesiones óseas traumáticas ni destructivas.

Impresión diagnóstica:
Pequeña hernia hiatal por deslizamiento. Ateromatosis aórtica y de troncos supraaórticos. Leve dilatación de arterias bronquiales.